Informe de TC de tórax

Hallazgos:
Derrame pleural bilateral de moderada cuantía. Condensación atelectásica de ambos riñones inferiores. Opacidades parenquimatosas bilaterales intersticio alveolares y más condensante del riñón izquierdo en su segmento superior. Algunas áreas aisladas de enfisema centro acinar y bronquiectasias periféricas en el lóbulo superior derecho. Tubo endotraqueal bien situado. Cardiomegalia a expensas de cavidades ventriculares no hay derrame pericárdico significativo. No hay adenopatías mediastínicas. Trayecto de sonda enteral. Vía venosa central izquierda con extremo distal en vena innominada.

Impresión diagnóstica:
Derrame pleural bilateral. Opacidades parenquimatosas bilaterales. Cardiomegalia.